Tomografía computada de tórax

Descripción de hallazgos:
Árbol tráqueo-bronquial principal permeable. Grandes vasos mediastínicos de trayecto y calibre normal. Pulmones bien insuflados, sin imágenes de condensación ni nódulos. Actualmente no se observa la opacidad focal basal izquierda presente en examen previo. No se observa derrame pleural. No se observa linfonodos mediastínicos aumentados de tamaño. Corazón de tamaño normal. Reservorio de quimioterapia en pared torácica izquierda, con extremo de catéter en vena cava superior.

Impresión diagnóstica:
Examen sin hallazgos de significado patológico.